TOMOGRAFÍA COMPUTADA DE TÓRAX

HALLAZGOS:
Vía aérea traqueo bronquial permeable, con imágenes en su pared posterior que pudiesen corresponder a secreciones. Múltiples focos nodulares de relleno alveolar en ambos campos pulmonares. Algunas de estas imágenes se observaban en tomografía previa respecto a la cual han aumentado de tamaño, y han aparecido nuevas. Superficies pleurales y pericárdicas sin lesiones. Corazón de tamaño normal. El calibre y trayecto de los grandes vasos mediastínicos es normal. El tronco de la arteria pulmonar mide 26 mm y la aorta ascendente 28 mm. Adenopatías subcarinales , prevasculares y paratraqueales, de aspecto confluente en la región subaortica. Esqueleto óseo sin lesiones óseas destructivas.

IMPRESIÓN DIAGNÓSTICA:
Patrón de relleno alveolar multifocal nodular, las lesiones han aumentado de tamaño progresivamente desde marzo 2014, lo que sugiere enfermedad neoplásica. Adenopatías mediastínicas.